Informe de TC de tórax

Descripción de hallazgos:
Tráquea y bronquios permeables, de calibre conservado. Bandas atelectásicas en ambos lóbulos inferiores. Ascenso del hemidiafragma izquierdo. No se observan focos de condensación ni nódulos sospechosos. Superficies pleurales normales. Grandes vasos del mediastino de trayecto y calibre conservado. Placas de ateroma en la pared aórtica y arterias coronarias. Corazón de tamaño normal. Linfonodos hiliares y mediastínicos normales. No se observan lesiones óseas.

Impresión:
Bandas atelectásicas basales bilaterales. Aterosclerosis aórtica y coronaria.